TC de tórax
Hallazgos: Vía aérea principal permeable. No se observa focos de condensación. Pequeño nódulo de 2 mm en el segmento medial del lóbulo medio (imagen 241), sin cambios. No se observa derrame pleural. Grandes vasos mediastínicos permeables. Corazón de tamaño normal. Linfonodos mediastínicos de tamaño normal. Esqueleto torácico sin lesiones destructivas.
Impresión: Pequeño nódulo pulmonar de lóbulo medio de naturaleza indeterminada, sin cambios.